DESCRIPCIÓN DE HALLAZGOS: Neumotorax laminar a derecha. Fractura del arco posterior del la 8° , 9° y 10° costilla derecha. Arbol traqueobronquial principal permeable. Focos de condensación en ambos lóbulos inferiores, posiblemente por fenómenos atelectásicos. No se observa derrame pleural. Aorta de trayecto y calibre normal. Pequeña placa calcificada en la aorta descendente proximal. No se observa linfonodos mediastínicos aumentados de tamaño. Camaras cardiacas de tamaño normal. No se observa derrame pericárdico. Calcificaciones en arteria coronaria descendente anterior. IR: Fr
IMPRESIÓN: Saluda